TOMOGRAFÍA COMPUTADA DE TÓRAX
DESCRIPCIÓN DE HALLAZGOS: Tráquea y bronquios principales permeables. No se observa focos de condensación ni nódulos pulmonares sospechosos. No se observa derrame pleural. Grandes vasos mediastínicos de trayecto y calibre normales. Pequeñas calcificaciones no oclusivas en el lumen del tronco venoso braquiocefálico izquierdo. Corazón de tamaño normal, con líquido pericárdico laminar, sin cambios. No se observa linfonodos mediastínicos mayores a 10 mm. Estructura ósea sin lesiones de aspecto agresivo.
IMPRESIÓN: Examen sin evidencia de diseminación al tórax. Resto sin cambios.